Tomografía computada de tórax
Descripción de hallazgos: Vía aérea principal y central permeable. No se observan focos de condensación ni nódulos sospechosos. Superficies pleural y pericárdica sin alteraciones. No se observan adenopatías mediastínicas. Corazón de tamaño normal. Grandes vasos mediastínicos de calibre y trayecto normales. Escasas placas de ateroma calcificadas en el arco aórtico y en el origen de la subclavia izquierda. Placas de ateroma calcificadas en la arteria coronaria descendente anterior y algunas placas en la válvula aórtica. Múltiples lesiones óseas, la mayoría de ellas de aspecto esclerótico-blástico que comprometen el esqueleto visible. Además, existen algunas lesiones de comportamiento osteolítico. Existe una fractura en hueso patológico en el cuerpo vertebral T9 con con acuñamiento de la plataforma superior e inferior. El cuerpo vertebral T11 muestra una erosión en su plataforma inferior.
Impresión diagnóstica: Extenso compromiso metastásico óseo de predominio en la columna vertebral, con una fractura en hueso patológico en el cuerpo vertebral T9. Ateromatosis aórtica y coronaria.